TC de tórax
Descripción de hallazgos: Examen técnicamente adecuado, con buena opacificación de la arteria pulmonar y sus ramas. No se observa defectos de llene en el árbol arterial pulmonar compatibles con trombos. Tronco de la arteria pulmonar de 25 mm de diámetro. Cámaras cardiacas de tamaño conservado, con relación VD/VI < 1. Pericardio sin alteraciones. Algunas placas ateromatosas calcificadas en el cayado aórtico. Adenopatías mediastínicas subaórticas, paratraqueales inferiores bilaterales, subcarinales e hiliares bilaterales de hasta 15 mm. Leve derrame pleural bilateral. Hernia hiatal por deslizamiento. Árbol traqueo-bronquial principal permeable. No se observa focos de condensación. Leve enfisema centrolobulillar y paraseptal. Nódulo pulmonar sólido en el segmento medial del lóbulo medio de 7 mm (imagen 129), Atelectasias subsegmentarias bibasales. Esqueleto torácico sin lesiones traumáticas ni destructivas. Incidentalmente se observan cálculos calcificados en la vesícula biliar.
Impresión: Examen sin evidencias de tromboembolismo pulmonar. Adenopatías hiliares y mediastínicas. Nódulo pulmonar en el lóbulo medio, indeterminado. Leve derrame pleural bilateral. Mínimo enfisema pulmonar. Ateromatosis aórtica. Hernia hiatal. Colecistolitiasis.